Descripción de hallazgos: Examen técnicamente adecuado, con buena opacificación de la arteria pulmonar y sus ramas. Defecto de llene central en la rama segmentaria apical del lóbulo inferior derecho, compatible con trombo agudo. El tronco de la arteria pulmonar mide 22 mm de diámetro. Cámaras cardiacas de tamaño conservado, con relación VD/VI < 1. Grandes vasos mediastínicos de calibre conservado. En particular, no se observa extravasación del medio de contraste. Adenopatía paraaórtica, sin cambios significativos. Superficies pleurales y pericardio sin alteraciones. Arbol traqueo-bronquial principal permeable, con algunas secreciones en la tráquea y en el bronquio principal izquierdo. Tubo traqueal con extremo distal a 40 mm de la carina, bien posicionado. Persiste el leve aumento de atenuación del parénquima y algunas opacidades nodulares peribronquiales mal definidas en el segmento anterior de lóbulo superior derecho y del LM, sin variaciones significativas. Condensación atelectasica en los segmentos basales posteriores de lóbulos inferiores, sin cambios. Nódulos pulmonares de hasta 5 mm en el lóbulo medio, de morfología poligonal, y enfisema centroacinar aislado y leve paraseptal, con algunos quistes enfisematosos subpleurales, sin cambios. Estabilidad de la fractura conminuta del tercio medio de la clavícula derecha.
Impresión diagnóstica: Tromboembolismo pulmonar agudo segmentario derecho, sin signos de sobrecarga ventricular. Examen sin evidencia de sangrado activo en el tórax. El resto del estudio no presenta cambios significativos.